Antecedentes clínicos: Hemoptisis. Control nódulo pulmonar en lóbulo inferior izquierdo de reciente aparición. Se dispone tomografía computada previa del 20 noviembre de 1018 para comparar.
Descripción de hallazgos: Resolución completa del nódulo pulmonar en lóbulo inferior izquierdo visible en estudio previo. Tráquea y bronquios de calibre de normal, permeables. No se observa aparición de focos de condensación. Banda atelectásicas bibasales. Atelectasia parcial del lóbulo medio sin cambios. Superficies pleurales normales. Corazón de tamaño normal. Grandes vasos sin cambios. Dilatación de la aorta ascendente. No se han agregado adenopatías. Cambios degenerativos y desviación levoconvexa la columna dorsal. Acuñamiento vertebral dorsal inferior, sin cambios.
Impresión: Resolución completa de nódulo pulmonar en el lóbulo inferior izquierdo y de tapones mucosos bronquiales en el lóbulo superior derecho. Resto sin cambios.